Hallazgos: Vía aérea principal permeable. Tráquea de pared irregular. No se observa condensaciones ni nódulos de carácter sospechoso. Retículo subpleural bilateral con predominio en lóbulos inferiores asociado a algunas bronquiolectasias por tracción, vidrio esmerilado y bandas parenquimatosas subpleurales, así como algunas osificaciones de dendriformes bilaterales. No se observa panalización. Opacidad en banda pleuroparenquimatosa apical derecha, con algunos nódulos calcificados, de aspecto residual. Placas pleurales calcificadas bilaterales, una de ellas sobre la cúpula diafragmática derecha. Enfisema paraseptal leve y trazas de centrolobulillar. Corazón aumento de tamaño a expensas de cavidades izquierdas, la pared lateral del VI está adelgazada presenta una imagen lineal hipodensa subendocárdica. Calcificaciones de las arterias coronarias y signos de revascularización miocárdica. No se observa derrame pericárdico. Grandes vasos mediastínicos de calibre normal. Calcificaciones parietales de la aorta. No se observa linfonodos mediastínicos mayores de 10 mm. Esqueleto torácico sin lesiones traumáticas ni destructivas. Nódulos tiroideos bilaterales. Hernia hiatal por deslizamiento. Suturas de esternotomía. Colecistolitiasis. Quistes renales izquierdos.
Impresión: Enfermedad pleuropulmonar fibrosante con características de enfermedad relacionada a asbesto. Enfisema pulmonar. Ateromatosis aortocoronaria. Bocio nodular. Colelitiasis. Hernia hiatal. Dilatación del VI, con secuela de infarto de pared lateral.